Descripción de hallazgos: Cánula de traqueostomía bien situado, a 35 mm de la carina. Tráquea y bronquios principales permeables. Disminución del derrame pleural actualmente laminar bilateral. También han disminuido las atelectasias bibasales siendo subsegmentarias en base derecha y de los segmentos basales en lóbulo inferior izquierdo. Nódulos pulmonares bilaterales sin cambios significativos. No se han agregado otros nódulos ni focos de condensación. Grandes vasos y corazón sin cambios. Vías venosas en aurícula derecha. Esófago sin cambios. No han aparecido colecciones mediastínicas. Tampoco se observan adenopatías mediastínicas o hiliares. Sonda enteral avanzada abdomen.
Impresión diagnóstica: Nódulos pulmonares bilaterales sin cambios. Derrame pleural bilateral laminar y de menor cuantía, con disminución de las atelectasias bibasales. Resto del estudio sin cambios.